INFORME DE TC DE TÓRAX

DESCRIPCIÓN DE HALLAZGOS:
Árbol traqueo-bronquial principal permeable. Como variante anatómica se identifica bronquio traqueal accesorio para el segmento apical del LSD. Pulmones sin imágenes de condensación. En el LSD se observa una masa con densidad de partes blandas, de bordes bien definidos, que presenta escaso realce con el uso de contraste, desplaza sin comprometer los bronquios y elementos vasculares adyacentes, mide 40 x 37 mm, se encuentra rodeada por aéreas con atenuación en vidrio esmerilado y en “empedrado”, sugerentes de hemorragia. Opacidad nodular cavitada en el LSD de 12 mm. Nódulo de 4 mm en el segmento lateral del LM (imagen 164) y en el segmento basal posterior del LII de 2 mm (imagen 195) Superficies pleurales y pericardio sin alteraciones. No se identifica neumotórax. Corazón de tamaño normal. Calcificaciones en los velos de la válvula aórtica. Grandes vasos mediastínicos de trayecto y calibre normales. No se observa linfonodos mediastínicos aumentados de tamaño. Esqueleto torácico sin lesiones traumáticas ni infiltrativas evidentes. Pequeñas hernias diafragmáticas posteriores bilaterales. El riñón izquierdo presenta menor realce que su contralateral y moderada dilatación de la pelvis renal.

IMPRESIÓN:
Masa pulmonar y opacidad nodular cavitada en el LSD, de aspecto neoplásico secundario. Dentro de los diagnósticos diferenciales, parece menos probable granunolomatosis con poliangeitis (enfermedad de Wegener). Pequeños nódulos pulmonares bilaterales de naturaleza indeterminada. Moderada hidronefrosis y signos de nefropatía a izquierda.